Tomografía computada de tórax

Antecedentes clínicos:
Cáncer de endometrio. No se cuenta con exámenes previos.

Hallazgos:
Vía aérea principal permeable. No se observa focos de condensación. Nódulo sólido 4 mm en el segmento apical del lóbulo superior derecho (imagen 74). Nódulo paracisural derecho de 5 mm, con aspecto de linfonodo intrapulmonar. Nódulo sólido de 5 mm en el segmento basal lateral del lóbulo inferior derecho (imagen 182). Nódulo subsólido de 10 mm en el segmento superior del lóbulo inferior izquierdo (imagen 154). No se observa derrame pleural. Superficie pleural lisa. Grandes vasos mediastínicos permeables y de calibre conservado. Placas de ateroma calcificadas parietales aórticas. Corazón de tamaño normal. No se observa derrame pericárdico. No se identifica adenopatías mediastínicas, hiliares ni axilares. Pequeños nódulos hipodensos tiroideos bilaterales, el mayor en el lóbulo izquierdo de 8 mm. Esqueleto torácico sin lesiones destructivas.

Impresión:
Nódulos pulmonares bilaterales de naturaleza indeterminada, uno de ellos subsólido en el lóbulo inferior izquierdo. Se sugiere controlar en 3 meses. Ateromatosis aórtica. Nódulos tiroideos.